Informe de TC de tórax
Hallazgos: Aorta torácica de trayecto y calibre conservados en todos sus segmentos. Presenta un calibre máximo en aorta ascendente de hasta 36mm. Persiste sin cambios significativos el engrosamiento parietal aórtico de la porción descendente, el cual muestra hiperdensidad en adquisición no contrastada, es predominantemente excéntrico, continuo, con un grosor máximo de 8 mm y que se origina inmediatamente distal a la emergencia de la arteria subclavia izquierda. Se observa de tenue realce adventicial, no cuantificable. No se identifican flaps de disección ni estenosis. Escasas placas parietales calcificadas aórticas. Los vasos supraaórticos son de calibre y trayecto conservados, no identificando engrosamiento parietal. Tronco de la arteria pulmonar de 27 mm de diámetro. Leve derrame pleural izquierdo, de densidad líquida, sin variación significativa. Pericardio sin alteraciones. Corazón de tamaño normal. Calcificaciones en el plano valvular mitral. Árbol traqueo-bronquial principal permeable. Atelectasias subsegmentarias de segmentos basales posteriores de los lóbulos inferiores. Pequeño nódulo tiroideo derecho de 7 mm. Resto del estudio sin cambios.
Impresión diagnóstica: Engrosamiento parietal aórtico sin cambios significativos y que por sus características sugieren la presencia de un hematoma intramural Standford tipo B. Algunos hallazgos hacen necesario considerar una vasculitis subyacente. Leve derrame pleural izquierdo, sin cambios. Atelectasias bibasales. Ateromatosis aórtica.